Hallazgos: Árbol traqueo-bronquial principal permeable. Focos de condensación periféricos en ambos lóbulos inferiores, asociado a opacidades en vidrio esmerilado parcheadas de predominio periférico que los lóbulos superiores y lóbulo medio. Bandas parenquimatosas lingulares. No se observan nódulos sospechosos. Superficies pleurales y pericardio sin alteraciones. Corazón de tamaño normal. Grandes vasos mediastínicos de trayecto y calibre normales. No se observan linfonodos mediastínicos aumentados de tamaño. Esqueleto torácico sin lesiones.
Impresión: Hallazgos altamente sugerentes de neumonía multifocal por COVID-19.